INFORME DE TC DE TÓRAX

DESCRIPCIÓN DE HALLAZGOS:
La arteria pulmonar y sus ramas presentan adecuada opacificación tras la administración de medio de contraste. Se identifica múltiples defectos de llenado correspondiente a trombos en la arteria pulmonar derecha con extensión a la arteria para el lóbulo superior y la arteria interlobar derechas, además de un defecto de llenado lineal en la arteria pulmonar izquierda. El tronco de la arteria pulmonar mide 27 mm de diámetro. La relación ventrículo derecho-izquierdo es mayor a 1. Corazón de tamaño conservado. No se identifica derrame pericárdico. Linfonodo precarinal aumentado de tamaño, mide 14 mm de diámetro. No se identifica otros linfonodos mediastínicos aumentados de tamaño. Aorta y sus ramas principales de calibre conservado, con algunas placas de ateroma calcificadas parietales. Disminución de volumen del campo pulmonar izquierdo a expensas del lóbulo inferior. No se observa focos de condensación ni derrame pleural. Bandas atelectásicas bibasales.

IMPRESIÓN:
TEP de ambas arterias pulmonares principales, asociado a signos de sobrecarga de ventrículo derecho Signos de hipertensión pulmonar. Adenopatía mediastínica aislada. Ateromatosis cálcica de la aorta. Disminución de volumen del campo pulmonar izquierdo.